Hallazgos: Árbol traqueo-bronquial principal permeable. Trazas de enfisema centrolobulillar. Patrón micronodular con distribución perilinfática predominante en lóbulos superiores. Dos nódulos densamente calcificados en el segmento apicoposterior del LSI, el mayor de 12 mm (imágenes 61, 66) y otro de similares características en língula (imagen 150) y segmento superior del LID adyacente al plano cisural (imagen 156). Se observa también algunos nódulos sólidos subpleurales de hasta 10 mm en el segmento superior del LII (imagen 148) y segmento anterior del LSD. Otros pequeños nódulos menores de 4 mm en lóbulo superior derecho y ambos lóbulos inferiores (imágenes 84, 120, 150 y 154). No se identifica derrame pleural ni neumotórax. Corazón de tamaño normal. No se identifica derrame pericárdico. Calcificaciones de las arterias coronarias y del plano valvular aórtico. Grandes vasos mediastínicos de trayecto normal. Calcificaciones parietales de la aorta y vasos supraaórticos. Adenopatías mediastínicas de hasta 11 mm, algunas de ellas parcialmente calcificadas, en grupos paratraqueales inferiores bilaterales, de la ventana aorto-pulmonar y subcarinales. Adenopatías hiliares a derecha. Esqueleto torácico sin lesiones óseas traumáticas ni destructivas. Colelitiasis.
Impresión diagnóstica: Patrón nodular con distribución perilinfática asociado a adenopatías mediastínicas e hiliares, algunas de ellas calcificadas, compatible con silicosis. Nodulos pulmonares parcialmente calcificados. Ateromatosis aortocoronaria. Esclerosis calcificada leve de la válvula aórtica. Colelitiasis.